TOMOGRAFÍA COMPUTADA DE TÓRAX

HALLAZGOS:
Examen con opacificación limite de la arteria pulmonar y sus ramas, en éstas condiciones no se observan defectos de llene en el árbol arterial pulmonar compatibles con trombos. El tronco de la arteria pulmonar mide 34 mm de diámetro. Cámaras cardiacas de tamaño conservado, con relación VD/VI > 1. Aorta ascendente de 42 mm de diámetro en este estudio no gatillado. La AC común izquierda se une al tronco braquiocefálico derecho, como variante. El resto del los grandes vasos mediastínicos por son de trayecto y calibre habitual. No se observa linfonodos mediastínicos aumentados de tamaño. Superficies pleurales y pericardio sin alteraciones. Arbol traqueo-bronquial principal permeable. Opacidades en vidrio esmerilado asociadas a engrosamiento septal liso, algunas con aspecto en empedrado, que comprometen todos los lóbulos pulmonares, de distribución predominantemente periférica. Se asocian a algunos focos de condensación en el segmento basal posterior del lóbulo inferior derecho. Algunas de las opacidades conforman el signo del atolón y otras presentan un patrón peri lobulillar con arcadas. Esqueleto torácico sin lesiones de aspecto agresivo. Nódulo hipodenso tiroideo derecho parcialmente calcificado.

IMPRESIÓN DIAGNÓSTICA:
Examen sin evidencia de tromboembolismo pulmonar. Hallazgos altamente sugerentes de neumonía por covid 19, con algunos signos que pueden ser observados en neumonia organizada. Dilatación de la aorta ascendente. Aumento de calibre de la arteria pulmonar. Nódulo tiroideo derecho.